Descripción de hallazgos: Tráquea y bronquios permeables y de calibre conservado. Parénquima pulmonar de estructura conservada, sin focos de condensación ni nódulos sospechosos. Opacidades lineales de aspecto atelectásico subsegmentaria en la base del hemitórax izquierdo. Derrame pleural derecho marginal. Grandes vasos de trayecto y calibre conservado. El tronco de la arteria pulmonar principal mide 26 mm. Corazón de tamaño normal. Moderado derrame pericárdico. Vía venosa derecha en vena cava superior. Catéter de hemodiálisis con extremo en vena cava inferior. Linfonodos hiliares y mediastínicos de tamaño normal.
Impresión: Derrame pleural marginal derecho. Moderado derrame pericárdico.